TC DE TÓRAX

DESCRIPCIÓN DE HALLAZGOS:
Árbol tráqueo-bronquial principal permeable. Algunas bronquiolectasias cilíndricas en ambos lóbulos inferiores, mayor a izquierda asociada a hipodensidad del parénquima y menor cantidad de vasos. Nódulo pleural basal izquierdo, con densidad líquida, de 29 mm, parcialmente calcificado en su periferia, y asociada a bandas cicatriciales en el parénquima pulmonar vecino. Opacidades en banda de aspecto atelectásico bilaterales. Pulmones sin focos de condensación ni nódulos sospechosos. Pequeña opacidad mal delimitada en la relación a la cisura menor, próxima al segmento medial del LM, inespecífica. Grandes vasos mediastínicos de trayecto y calibre normal. Placas de ateroma calcificadas en las arterias coronarias y en el arco aórtico. Corazón de tamaño normal. No se observa derrame pleural. No se observa linfonodos mediastínicos aumentados de tamaño. Gran hernia hiatal con ascenso de cuerpo y fondo gástrico. No se observan lesiones destructivas en el esqueleto óseo. Cambios degenerativos de la columna dorsal. Bloque vertebral de vértebra dorsal media, con plataforma superior con leve acuñamiento anterior. Fracturas costales izquierda antiguas y consolidadas.

IMPRESIÓN:
Examen sin evidencia de diseminación intratorácica de su patología de base. Nódulo pleural basal izquierdo, con densidad líquida, de aspecto residual-cicatricial. Ateromatosis coronaria y aórtica. Hernia hiatal por deslizamiento.